Descripción de hallazgos: Artefacto por movimiento respiratorio, mayor en las bases, que disminuye la calidad de imagen. Vía aérea principal permeable. Dilataciones bronquiales cilíndricas en los segmentos basales del lóbulo inferior izquierdo. No se observa focos de condensación. Bandas atelectásicas en los lóbulos inferiores. Trazas de enfisema pulmonar centrolobulillar y leve enfisema paraseptal. No se identifica derrame pleural. Grandes vasos mediastínicos y de calibre conservado. Placas de ateroma calcificadas y no calcificadas aórticas y en troncos supraaórticos. Corazón de tamaño normal, no se observa derrame pericárdico. Pequeña hernia hiatal por deslizamiento. No se observaron adenopatías. Sin lesiones óseas de carácter agresivo. Secuelas de fractura en sexto y séptimo arcos costales posteriores derechos.
Impresión diagnóstica: Sin evidencias de diseminación torácica. Enfisema pulmonar. Ateromatosis aórtica. Bronquiectasias aisladas en el lóbulo inferior izquierdo.